Tomografía computada de tórax

Descripción de hallazgos:
Vía aérea principal permeable. Atelectasia parcial del lóbulo inferior izquierdo. Leve enfisema pulmonar centrolobulillar. Leve derrame pleural izquierdo. Moderado neumomediastino inferior que se distribuye predominantemente en la región inferior y se extiende hacia el retroperitoneo. Cambios postquirúrgicos en la región de la unión gastroesofágica, adyacentes a neumomediastino. El esófago se encuentra dilatado, con contenido de retención, presenta una sonda avanzada hacia el abdomen. No se logra identificar un defecto parietal esofágico delimitado en este estudio sin contraste. Vasos del mediastino calibre conservado, con placas de ateroma calcificadas parietales. Corazón de tamaño normal. No se observa derrame pericárdico. Linfonodos mediastínicos paratraqueales inferiores izquierdos de hasta 11 mm. Leve disminución de altura de cuerpos vertebrales dorsales inferiores. Deformidad de la pared torácica izquierda, con secuelas de fracturas.

Impresión:
Moderado neumomediastino y retroneumoperitoneo, posiblemente secundarios a perforación esofágica. Leve derrame pleural izquierdo. Adenopatías mediastínicas. Ateromatosis aórtica. Leve enfisema pulmonar.